Hallazgos: En comparación con examen previo impresiona leve mayor compromiso pulmonar bilateral, de predominio en lóbulos inferiores, con patrón retículo nodular, opacidades lineales y múltiples focos de condensación. En el presente control se observa leve derrame pleural a izquierda y moderado a derecha. Grandes vasos de configuración y calibre conservado. Linfonodos mediastínicos levemente aumentados de tamaño, sin cambios con respecto a examen previo Corazón de tamaño normal. Leve derrame pericárdico en menor cuantía con respecto a estudio anterior.
Impresión diagnóstica: Hallazgos compatibles con infección por germen oportunista con leve mayor compromiso con respecto a estudio previo. Derrame pleural bilateral leve a izquierda y moderado a derecha no presente en último estudio. Leve derrame pericardico de menor cuantía que último estudio.